Antecedentes:
Cáncer de colon IV, hipertensión arterial. Se compara con examen de diciembre de 2016.

Descripción de hallazgos:
Vía aérea principal permeable. Pequeñas impactaciones mucosas en la vía periférica del lóbulo superior derecho. No se observa focos de condensación. Pequeños nódulos calcificados derechos, sin variaciones. El nódulo subpleural del segmento basal posterior del lóbulo inferior derecho ha disminuido de tamaño de 9 a 5 mm (imagen 237), también ha disminuido de tamaño un nódulo del segmento anterior del lóbulo superior derecho de 6 a 3 mm (imagen 140) y otros dos pequeños nódulos de 4 mm de lóbulo superior izquierdo han disminuido a 2 mm (imágenes 137 y 113). Los restantes nódulos pulmonares permanecen estables. No han aparecido otros nódulos. No se observa derrame pleural. Grandes vasos mediastínicos permeables y de calibre conservado. Placas de ateroma calcificadas parietales aórticas. Reservorio en pared torácica izquierda con catéter con extremo distal insinuado en vena cava superior. Corazón de tamaño normal. No se observa derrame pericárdico. Calcificaciones coronarias. No se identifica adenopatías mediastínicas. Esqueleto torácico sin lesiones infiltrativas.

Impresión:
Disminución de tamaño de algunos nódulos pulmonares. Ateromatosis aortocoronaria. Resto del estudio sin variaciones significativas.